TC DE TÓRAX

DESCRIPCIÓN DE HALLAZGOS:
Árbol traqueo-bronquial principal permeable. Pulmones hipoinsuflados. Opacidad de vidrio del lado difusas, bilaterales y con predominio gravitacional. Leve retículo subpleural basal bilateral. No se observan nódulos pulmonares mayores 5 mm de diámetro. No se identifica derrame pleural. Pericardio sin alteraciones. Corazón levemente aumentada tamaño. Ateromatosis aórtico coronario. Arteria carótida común derecha y carótida interna y externa derechas disminuida de calibre. Resto Grandes vasos mediastínicos de trayecto y calibre normales. Tronco arterial pulmonar 24 mm de diámetro. No se observan linfonodos mediastínicos aumentados de tamaño. Esqueleto torácico con cambios degenerativos. Nódulo tiroideo hipodenso en el lóbulo izquierdo de 11 mm de diámetro.

IMPRESIÓN:
Opacidades pulmonares bilaterales en vidrio esmerilado, probablemente secundarias a hipoventilación, menos probable inflamatorio-infeccioso. Nódulo tiroideo izquierdo. Ateromatosis aórtica y coronaria. Disminución de calibre de arteria carótida común, carótida interna y externa derechas.